TC de tórax

Hallazgos:
Árbol tráqueo-bronquial principal permeable. Grandes vasos mediastínicos de trayecto y calibre normal. Pulmones hipoinsuflados. Pequeños granulomas calcificados menores de 3 mm bilaterales. Derrame pleural bilateral, mayor a izquierda, asociado a gruesas bandas atelectásicas bibasales. No se observa linfonodos mediastínicos aumentados de tamaño. Corazón de tamaño normal. Leve derrame pericárdico

Impresión diagnóstica:
Derrame pleural bilateral, mayor a izquierda. Leve derrame pericárdico.